Tomografía computada de tórax
Hallazgos: Arteria pulmonar y sus ramas lobares y segmentarias permeables, de calibre y trayecto conservados, sin imágenes intraluminales sugerentes de trombos. Aorta de trayecto y calibre normales. Cavidades cardíacas de características habituales. No observo linfonodos mediastinicos aumentados de tamaño. Tráquea y bronquios principales permeables. No se identifican focos de condensación en ambos campos pulmonares. Pequeño nódulo de 3 mm en vértice pulmonar derecho. Derrame pleural derecho. A lo menos 3 Hipodensidades hepáticas inespecíficas de hasta 10 mm.
Impresión diagnóstica: Examen negativo para TEP actual. Derrame pleural derecho. Nódulo inespecífico en vértice pulmonar derecho. Hipodensidades hepaticas tambien inespecificas que de estimarse necesario se sugiere complementar su estudio con TC de abdomen y pelvis.